HALLAZGOS: Árbol traqueobronquial principal permeable. No se observa foco de condensación. Nódulos pulmonares sólidos en el pulmón derecho (imágenes 81, 93, 95, 117), el mayor de ellos de 7 mm ubicado en el segmento superior del LID. Nódulo pulmonar cisural lenticular, benigno en relación a cisura mayor izquierda (imagen73). Nódulos pulmonares sólidos en el pulmón izquierdo (imagen 83, 111) de 2 mm, ubicados en el segmento superior del LII y en el segmento basal lateral del LII, respectivamente. Superficies pleurales y pericárdica sin alteraciones. Grandes vasos mediastínicos de trayecto y calibre conservados. El tronco de la arteria pulmonar mide 21mm. Ateromatosis cálcica de arco aórtico y escasas calcificaciones en arteria coronaria derecha. No se observa ateromatosis cálcica en aorta ascendente. Stent en arteria circunfleja. No se observa linfonodos mediastínicos o hiliares aumentados de tamaño. Esqueleto óseo torácico sin lesiones de aspecto traumático ni infiltrativas.
IMPRESIÓN: Pequeños nódulos pulmonares sólidos bilaterales indeterminados. Ateromatosis cálcica en cayado aórtico, escasas calcificaciones en arteria coronaria derecha. Stent en arteria circunfleja.